Informe de TC de tórax
Descripción de hallazgos: Tráquea y bronquios principales permeables, de calibre conservado. Aorta y vasos supraaórticos con placas ateromatosas calcificadas. Calcificaciones a nivel del anillo aórtico. Tronco de la arteria pulmonar de calibre normal. Linfonodos mediastínicos aumentados de tamaño, aortopulmonares y paratraqueales. También se observa un linfonodo hiliar derecho aumentado de tamaño. Enfisema pulmonar. Áreas de atenuación en vidrio esmerilado y retículo intralobulillar en los lóbulos superiores. Opacidad pulmonar focal alargada de base pleural en el segmento basal posterior del lobulo inferior izquierdo, de aproximadamente 4 cm de longitud en el eje mayor. En el segmento basal posterior del lobulo inferior derecho se observa otras pequeñas opacidades pulmonares periféricas de base pleural. Bronquiectasias bilaterales de bronquios principales y de las ramas segmentarias específicamente de lóbulo medio derecho, língula y segmentos basales asociado a engrosamiento de sus paredes.
Impresión diagnóstica: Imágenes compatibles con EPOC (enfisema y enfermedad de la vía aérea). Las opacidades pulmonares focales posiblemente corresponden a focos neumónicos. Se sugiere controlar.